TC de tórax
Descripción de hallazgos: Árbol tráqueo-bronquial principal permeable. Incontables nódulos y masas pulmonares bilaterales de distribución al azar, algunos de ellos cavitados o con hipodensidad central y que especialmente en la periferia y las bases pulmonares constituyen conglomerados. Escaso derrame pleural derecho. Grandes vasos mediastínicos de trayecto normal, con placas de ateroma parietales aórticas. Defectos de llene en ramas arteriales pulmonares lobares y segmentarias en forma bilateral, compatibles con trombos. El tronco de la arteria pulmonar mide 29 mm. Corazón de tamaño normal. No se observa linfonodos mediastínicos aumentados de tamaño. Pérdida de definición de la pared posterior de la vesícula, adyacente a la cual se observa un área hipodensa mal delimitada que compromete el parénquima hepático. Leve dilatación de la vía biliar intra y extrahepática. Linfonodos en el ligamento gastrohepático de hasta 9 mm.
Impresión: Nódulos pulmonares bilaterales compatibles con implantes secundarios. Signos de tromboembolismo pulmonar bilateral, sin sobrecarga ventricular derecha. Hallazgos sugerentes de neoplasia vesicular. Se sugiere complementar estudio con TC de abdomen y pelvis con contraste.